Hallazgos:
Examen técnicamente adecuado, con buena opacificación de la arteria pulmonar y sus ramas. No se observan defectos de llene endovasculares en el árbol arterial pulmonar compatibles con trombos. Tronco de la arteria pulmonar de 26 mm de diámetro. Relación VD/VI < 1. Ambos valores en rango normal. Grandes vasos mediastínicos sin alteraciones, con algunas placas calcicas parietales. Dilatación de venas ázigos y hemiázigos, inespecífica. Linfonodos mediastínicos de tamaño normal. Corazón de tamaño normal. Superficies pleurales y pericardio sin alteraciones. Árbol traqueo-bronquial principal permeable. Pulmones adecuadamente insuflados, sin imágenes de condensación. Nódulo calcificado de 3 mm. en segmento anteromedial izquierdo. Atelectasias subsegmentarios en lóbulo medio y basales derechas. Hernia diafragmática posterior derecha, ya descrita. Nódulo tiroídeo izquierdo, sin cambios.

Impresión:
Examen sin signos actuales de tromboembolismo pulmonar. Atelectasias subsegmentarias en lóbulo medio y basales derechas Hernia diafragmática posterior derecha, sin variación con respecto a examen previo. Nódulo tiroídeo izquierdo, sin cambios.